TC de tórax
Hallazgos: Actualmente se observa un neumotórax marginal apical. El tubo de drenaje pleural se ubica a la altura del arco aórtico en la región anterior derecha. En cortes finos no se visualizan bulas apicales. No se observan focos de condensación ni nódulos pulmonares. Superficies pleurales normales, sin derrame. Grandes vasos de configuración y calibre conservado. Corazón de tamaño normal. No se observan linfonodos hiliares o mediastínicos aumentados de tamaño. Glándulas suprarrenales normales. Tiroides sin alteraciones.
Impresión: Neumotórax espontáneo derecho en tratamiento.